TOMOGRAFÍA COMPUTADA DE TÓRAX

HALLAZGOS:
Tronco de la arteria pulmonar adecuadamente contrastado y permeable, mide aproximadamente 24 mm. No se observan defectos de llene compatibles con trombo en las ramas principales ni segmentarias. Corazón de tamaño normal. No se observan trombos intracavitarios. Árbol traqueo bronquial principal permeable y de calibre normal. Pulmones sin imágenes de condensación. Nódulo subpleural de 5 mm en el segmento basal posterior del lóbulo inferior derecho. No se observan linfonodos mediastínicos aumentados de tamaño. Aorta permeable y de calibre normal.

IMPRESIÓN:
Examen negativo para TEP. Pequeño nódulo subpleural derecho de naturaleza indeterminada.